TC de tórax

Descripción de hallazgos:
Leve artefacto de movimiento. Árbol traqueo-bronquial principal permeable. No se identifican imágenes de condensación ni nódulos pulmonares mayores de 5 mm. Algunos pequeños nódulos de hasta 3 mm, inespecífico, Grandes vasos mediastínicos de calibre conservado. Tronco arteria pulmonar de 26 mm. Placas calcificadas parietales aórticas y en vasos supraaórticos, estos últimos algo elongados. Superficies pleurales y pericardio sin alteraciones. Corazón de tamaño normal. Extensas calcificaciones en el plano del anillo mitral. Calcificaciones en vasos coronarios. Linfonodos mediastínicos e hiliares menores de 10 mm. Esqueleto torácico sin lesiones agresivas. Cambios degenerativos en columna dorsal.

Impresión:
Esclerosis calcificada del anillo mitral. Ateromatosis aortocoronaria y de los vasos supraaórticos. Pequeños nódulos pulmonares inespecíficos.